Hallazgos:
Examen técnicamente adecuado, con buena opacificación de la arteria pulmonar y sus ramas. Se identifican múltiples defectos de llene en el árbol arterial pulmonar, de distribución bilateral, que comprometen las ramas para los segmentos basales de forma bilateral, para el lóbulo medio, ramas lingulares y ambos lóbulos superiores. Tronco de la arteria pulmonar de 27 mm de diámetro. Corazón de tamaño normal, con cámaras derechas de tamaño aumentado, con una relación VD/VI mayor a 1 y con tenue abombamiento del septum hacia la izquierda. Aorta de calibre normal, con placas ateromatosas calcificadas en el cayado y en la aorta descendente. No se observan linfonodos mediastínicos aumentados de tamaño. Superficies pleurales y pericardio sin alteraciones. Árbol traqueo-bronquial principal permeable. No se observa focos de condensación. Nódulo de 6 mm en el segmento lateral del lóbulo medio. Esqueleto torácico sin lesiones traumáticas ni infiltrativas evidentes.

Impresión diagnóstica:
Tromboembolismo pulmonar bilateral, asociado a dilatación de cavidades cardíacas derechas, como signo de sobrecarga. Ateromatosis aórtica. Nódulo pulmonar derecho, de naturaleza indeterminada.